TC de tórax

Descripción de hallazgos:
Árbol traqueo bronquial principal permeable. Estructuras vasculares mediastínicas sin alteraciones. No se observa linfonodos mediastínicos aumentados de tamaño. Insuflación pulmonar adecuada. No se observa focos de condensación. No se observa derrame pleural.

Impresión:
Examen sin hallazgos patológicos significativos.